Hallazgos:
Se compara con tomografía computada de julio 2009. Árbol tráqueo-bronquial principal permeable. Grandes vasos mediastínicos de trayecto y calibre normal. Pequeño nódulo calcificado en el lobulo superior izquierdo, sin variaciones. No han aparecido nuevos nódulos pulmonares. No se observa derrame pleural. No se observa linfonodos mediastínicos aumentados de tamaño. Corazón de tamaño normal.

Impresión:
Sin hallazgos de diseminación intratoracica de su enfermedad de base